Tomografía computada de tórax

Hallazgos:
Vía aérea central permeable. No se observan focos de condensación ni nódulos sospechosos. Nódulo calcificado de 3 mm en el segmento apicoposterior de lóbulo superior izquierdo (imagen 57), benigno. Superficies pleurales sin alteraciones en corazón de tamaño normal. No se observa derrame pericárdico. Grandes vaso mediastínicos de trayecto y calibre normales. No se observan adenopatías mediastínicas, hiliares ni axilares. Dos nódulos calcificados axilares izquierdos, sin significado patológico. Tiroides de tamaño normal. Lesión nodular hipodensa de 4 mm en el lóbulo tiroideo derecho. No se observan lesiones óseas traumáticas ni infiltrativas evidentes.

Impresión:
Estudio sin evidencia diseminación intratorácica del primario conocido.